Descripción de hallazgos:
Árbol traqueo-bronquial principal permeable, con escasas secreciones traqueo-bronquiales. Engrosamiento difuso de las paredes bronquiales, con algunas bronquiectasias cilíndricas. Pulmones hiperinsuflados, sin imágenes de condensación ni nódulos mayores de 5 mm. Extenso enfisema paraseptal y predominantemente centrolobulillar en ambos pulmones, asociado a bulas subpleurales apicales bilaterales de hasta 33 mm. Las bulas a derecha presentan discreto engrosamiento parietal. Escaso retículo intralobulillar subpleural de distribución bibasal Condensación y atelectasia parcial del segmento anterior y, en menor medida, del segmento apical, del lóbulo superior derecho. No se observa neumotórax. Superficies pleurales y pericardio sin alteraciones. Corazón de tamaño normal. Grandes vasos mediastínicos de trayecto y calibre normales. Placas calcificadas aortocoronarias y en troncos supraaórticos. No se observa linfonodos mediastínicos aumentados de tamaño. Esqueleto torácico sin lesiones traumáticas ni infiltrativas evidentes. Pequeña hernia hiatal por deslizamiento.

Impresión:
Condensación y atelectasia parcial del LSD, que puede ser de origen inflamatorio o neoplásico. Severo enfisema pulmonar. Ateromatosis aortocoronaria y de troncos supraaórticos. Pequeña hernia hiatal.